TC de tórax

Hallazgos:
Signos de fibrosis pulmonar y enfisema con bulas de hasta 5.4 cm. Al comparar con previo han regresado los focos de condensación bilateral y ha disminuido el vidrio esmerilado difuso. La aorta ascendente mide 36 mm y la descendente 25 mm. El tronco de la arteria pulmonar mide 26 mm. No se observa derrame pleural. Linfonodos mediastínicos levemente aumentados de tamaño. Corazón de tamaño normal. Sonda enteral avanzada al abdomen